Informe de TC de tórax

Hallazgos:
Tráquea y bronquios principales permeables. En el segmento basal posterior del lóbulo inferior derecho se identifica una masa microlobulada, que mide aproximadamente 40 x 30 mm en sus ejes anteroposterior y transverso. Determina obstrucción de los bronquios subsegmentarios para el segmento medial y posterior del lóbulo inferior derecho, y contacta la pleura mediastínica y el borde posterior de la vena pulmonar inferior derecha. En el mismo segmento, se identifica un nódulo satélite de 9 mm. Se identifican otros múltiples nódulos en el resto del parénquima pulmonar, el de mayor tamaño en el segmento lingular superior, de 9 mm (imagen 147). Engrosamiento nodular de la pleura mediastínica y de las cisuras, especialmente a derecha. No se observa derrame pleural. Corazón de tamaño normal. Pericardio sin alteraciones. Grandes vasos mediastínicos de calibre y trayecto normal. El tronco de la arteria pulmonar mide 27 mm. Adenopatía hiliar derecha, de 11 mm. Linfonodos subcarinales y subaórticos, de hasta 7 mm. Lesión esclerótica de 7 mm en cuerpo vertebral D6.

Impresión:
Masa pulmonar basal derecha, de aspecto neoplásico, puede corresponder a lesión primaria broncogénica. Múltiples nódulos pulmonares, de distribución al azar, compatibles con implantes secundarios. Engrosamiento nodular pleural a derecha, sugerente de implantes pleurales. Adenopatía hiliar derecha. Lesión esclerótica en cuerpo vertebral D6, de aspecto secundario.